Tomografía computada de tórax
Hallazgos: Árbol traqueobronquial permeable. Tráquea con morfología en “vaina de sable” con secreciones adheridas a sus paredes. Engrosamiento difuso de las paredes bronquiales de predominio en segmentos basales. Enfisema centrolobulillar moderado y paraseptal leve. Pequeños nódulos previamente descritos sin cambios. Foco de opacidades centrolobulillares en el segmento apicoposterior del LSI. no visibles en examen previo. Granuloma calcificado en base pulmonar derecha sin cambios. Pequeñas bandas atelectásicas en ambas bases pulmonares y algunas densidades lineales periféricas de aspecto intersticial inespecíficas. Superficie pleural y pericárdica sin alteraciones. Corazón de tamaño conservado. Calcificaciones de arterias coronarias sin cambios. Aorta ascendente dilatada, mide 4,3 centímetros de diámetro transverso, sin cambios respecto estudio previo y de calibre normal en el resto de su trayecto, con mínimas placas de ateroma calcificadas. Tronco de la arteria pulmonar mide 32 mm de diámetro transverso, sin cambios. No se observan linfonodos mediastínicas aumentados de tamaño. Lesión quística renal sin cambios respecto estudio previo. Engrosamiento nodular de la suprarrenal derecha de 10 mm.
Impresión diagnóstica: Enfisema centrolobulillar y paraseptal sin cambios. Engrosamiento de las paredes bronquiales. Foco de densidades centrolobulillares en el LSI, posiblemente de naturaleza inflamatoria infecciosa.